INFORME DE TC DE TÓRAX
HALLAZGOS: Árbol tráqueo-bronquial principal permeable. Engrosamiento bronquial de predominio basal. Enfisema de distribución centroacinar, de predominio hacia ambos lóbulos superiores. Opacidades de distribución centrolobulillar y en árbol en brote, de predominio hacia el lóbulo inferior izquierdo. Se observan dos nódulos en el lóbulo inferior izquierdo, uno de 6 mm (imagen 228) y otro nódulo de 8 mm (imagen 227). No se observan focos de condensación. No se observa derrame pleural. Corazón de tamaño normal. Pericardio sin alteraciones. Adenopatía paratraqueal alta izquierda, de hasta 11 mm en su eje menor. Se observan también algunos linfonodos mediastínicos prominentes. Esqueleto óseo torácico sin evidencias de lesiones traumáticas ni destructivas. Nódulo hepático hipodenso y de disposición periférico, de 11 mm en el segmento VI, con algunas calcificaciones puntiformes en su espesor.
IMPRESIÓN: Enfisema pulmonar. Signos de bronquiolitis infecciosa bibasal. Adenopatías mediastínicas, posiblemente reactivas. Pequeña lesión focal hepática inespecífica.